HALLAZGOS: Examen limitado por artefacto de movimiento respiratorio. Árbol traqueo bronquial principal permeable. Tubo traqueal posicionado a 55 mm de la carina. Múltiples áreas de condensación y vidrio esmerilado, distribuido en ambos campos pulmonares, de predominio peribronco-vascular, más marcado a izquierda. Atelectasias en ambos lóbulos inferiores, asociado a derrame pleural bilateral, minimo a izquierda y moderado a derecha. Corazón de tamaño normal. No se identifica derrame pericárdico. Placas de ateroma calcificadas en arterias coronarias. Grandes vasos mediastínicos de calibre y trayecto conservado. Ateromatosis cálcica de la aorta y de troncos supraaórticos. Catéter venoso central yugular derecho, con su extremo distal en la vena cava superior. No se observan linfonodos mediastínicos aumentados de tamaño. Fracturas no desplazadas de 6º y 7º arcos costales anteriores a derecha. Hígado disminuido de tamaño, con hipertrofia relativa del lóbulo izquierdo y caudado, de contornos nodulares, con densidad conservada. Vesícula biliar distendida, con contenido denso en su aspecto declive y algunos cálculos calcificados. Presencia de líquido libre peritoneal. Sonda enteral cruzando por el esófago, con su extremo distal infradiafragmático.
IMPRESIÓN: Neumonia multifocal de predominio izquierdo. Derrame pleural bilateral de predominio derecho asociado a atelectasias de ambos lóbulos inferiores. Ateromatosis cálcica de la aorta, tronco supraaórticos y arterias coronarias. Signos de daño hepático crónico. Colelitiasis.